TC de tórax

Hallazgos:
Via aerea superior y bronquios principales permeables. Calibre conservado. Corazón de configuración normal. No se observa derrame pericardico. Calcificaciones coronarias. Ateromatosis aortica. No se visualizan adenopatias mediastinicas. Focos de relleno alveolar y condensación periféricas en ambos pulmones de predominio en bases pulmonares, con áreas de opacidad en vidrio esmerilado adyacentes. También se reconocen algunos focos de engrosamiento de septos interlobulillares y patrón de empedrado en lóbulos superiores. No se evidencia derrame pleural.

Impresión:
Compromiso parenquimatoso pulmonar bilateral multifocal sugerente de neumopatía COVID19. Calcificaciones coronarias. Ateromatosis aortica.